DESCRIPCIÓN DE HALLAZGOS:
Vía aérea principal permeable. No se observan imágenes de condensación. Pequeños nódulos pulmonares de 3 mm paracisural en segmento basal anterior del lóbulo inferior derecho y en segmento basal posterior del lóbulo inferior izquierdo, que no han variado de tamaño respecto a examen previo. No se observa derrame pleural ni neumotórax. Grandes vasos mediastínicos de trayecto y calibre normales. Corazón de tamaño normal. Linfonodos mediastínicos de tamaño conservado.

IMPRESIÓN:
Pequeños nódulos pulmonares bilaterales estables en tamaño.